Informe de TC de tórax

Hallazgos:
Endoprótesis ubicada en arco aortico, permeable, sin signos de filtración. Su extremo proximal se encuentra adyacente al tronco braquicefalico, el cual se ve permeable. Oclision del origen de las arterias carótida y subclavia izquierdas, ambas con buen llene a distal con el contraste. Ésta recibe flujo desde arteria vertebral izquierda. Saco aneurismático subaórtico adecuadamente excluido por prótesis, sin flujo en su interior, su tamaño permanece similar al estudio previo, es de 3,4 x 2,6 cm. Protesis vascular carotido-subclavia izquierda trombosada. Puente arterial que comunica carótidas comúnes derecha e izquierda permeable. Cámaras cardiacas de tamaño normal, sin desviación de septo y con relación VD/VI menor a 1. Árbol tráqueo-bronquial principal permeable. Pulmones bien insuflados, sin imágenes de condensación. Enfisema centrilobulillar y paraseptal bilateral de predominio superior. Múltiples nódulos menores a 5 mm, de naturaleza indeterminada, sin cambios respecto a exmen previo., ubicados en : Segmento anterior de LSD.Segmento posterior de LSD, segmento medial de LM, segmento apicoposterior LSI, segmento superior de LII , segmento anteromedial de LII, segmento basal posterior de LII. No se observa derrame pleural. No se observa linfonodos mediastínicos aumentados de tamaño.

Impresión diagnóstica:
Endoprotesis aortica bien situada permeable sin signos de complicacion. Oclusion de aneurisma del ducto arterioso y de arterias subclavia y carótida izquierdas, Protesis subclavia izquierda trombosada. Enfisema pulmonar. Nódulos pulmonares múltiples de naturaleza indeterminada sin cambios.